Informe de TC de tórax

Hallazgos:
Granulomas calcificados en el lóbulo superior derecho. No se observan focos de condensación ni signos de enfermedad intersticial. Bronquios principales y segmentarias de calibre normal. Superficies pleurales sin alteración. Grandes vasos de configuración y calibre normal. Corazón sin alteraciones. Linfonodos hiliares y mediastínicos de tamaño y estructura conservada.

Impresión:
Examen sin hallazgos significativos.